TC DE TÓRAX

HALLAZGOS:
Tráquea y bronquios permeables, de calibre normal. Enfisema pulmonar centro lobulillar y paraseptal moderado - severo, con bulas de hasta 5.7 cm, la mayor de ellas en el pulmón izquierdo. Signos de enfermedad pulmonar intersticial caracterizado por opacidades lineales periféricas, asociado a vidrio esmerilado en estas mismas zonas. Bronquiectasias por tracción y algunas imágenes de panalización. Granulomas calcificados y bandas cicatriciales en los lóbulos superiores, asociado a engrosamiento pleural apical con aspecto de secuelas de tuberculosis. Focos de relleno alveolar y vidrio esmerilado en el lóbulo inferior izquierdo, que compromete principalmente el segmento superior, con aspecto de un compromiso infeccioso pulmonar. Grandes vasos de trayecto conservado. La arteria pulmonar prominente. Corazón de tamaño normal. Pericardio sin alteraciones. Linfonodos mediastínicos levemente aumentados de tamaño. Linfonodos hiliares derechos, calcificados.

IMPRESIÓN:
Enfisema pulmonar asociado a fibrosis. Secuela de tuberculosis en los lóbulos superiores. Ocupación del espacio aéreo y vidrio esmerilado en el lóbulo inferior izquierdo, con aspecto de compromiso infeccioso. Arteriosclerosis aórtica.